TC de tórax
Descripción de hallazgos: Examen con buena opacificación de la arteria pulmonar y sus ramas, limitado parcialmente por hipoinsuflación y artefactos de movimiento para la evaluación parenquimatosa. En este contexto no se observan defectos de llene en el árbol arterial pulmonar compatibles con trombos. Tronco de la arteria pulmonar de 22 mm de diámetro. Cámaras cardiacas de tamaño conservado, con relación VD/VI < 1. Los numerosos nódulos pulmonares bilaterales en su mayoría permanecen sin cambios, con algunos que han disminuido discretamente su tamaño. En control actual del de mayor tamaño mide 7 mm en el segmento basal lateral del lóbulo inferior derecho. Las dos imágenes quísticas pulmonares en el lóbulo superior derecho de hasta 18 mm, sin cambios. Tenues opacidades periféricas mal definidas de relleno alveolar en el segmento basal lateral del lóbulo inferior derecho. Discreta irregularidad de la superficie pleural derecha, sin variación. Grandes vasos mediastínicos permeables y de calibre conservado, con calcificaciones parietales aórticas y en algunos troncos supraaórticos. Aorta descendente y AC común izquierda elongadas. Corazón de tamaño conservado. Calcificaciones coronarias. Linfonodos mediastínicos menores de 10 mm. Hernia hiatal por deslizamiento, con ascenso del fondo gástrico al tórax. Cambios degenerativos de la columna torácica, con fractura antigua por acuñamiento del cuerpo vertebral T12. Fracturas de los arcos costales anteriores de la 3°a la 7ª costilla derecha y de la 4° a la 6°sexta izquierda, algunas de aspecto reciente. Calcificaciones de las partes blandas perihumerales bilaterales.
Impresión diagnóstica: Examen sin evidencias de tromboembolismo pulmonar. Pequeño foco de relleno alveolar en segmento basal lateral del lóbulo inferior derecho, que puede corresponder a pequeña condensación inicial. Nódulos pulmonares bilaterales, en su mayoría sin cambios significativos. Fracturas costales bilaterales, algunas de aspecto reciente. Hernia hiatal por deslizamiento. Ateromatosis aortocoronaria y de vasos supraaórticos.